DESCRIPCIÓN DE HALLAZGOS: Árbol tráqueo-bronquial principal permeable. Grandes vasos mediastínicos de trayecto y calibre normal. Pulmones bien insuflados, sin imágenes de condensación. Atelectasia subsegmentaria ambas bases. En la base izquierda, segmento basal posterior, se observan algunas bronquiectasias cilindricas. Nódulos de 3mm en el segmento anterior del lóbulo superior derecho, de 5 mm en el segmento basal anterior del lóbulo inferior derecho y dos nódulos de 4 mm en el segmento basal lateral del lóbulo inferior derecho. Granuloma calcificado de 5mm en segmento basal posterior derecho. Calcificación de 8mm adyacente al bronquio intermedio derecho. No se observa derrame pleural. No se observa linfonodos mediastínicos aumentados de tamaño. Corazón de tamaño normal.
IMPRESIÓN DIAGNÓSTICA: Nódulos pulmonares derechos de naturaleza indeterminada. Bronquiectasias en base izquierda.